Informe de TC de tórax

Hallazgos:
Examen técnicamente adecuado, con buena opacificación de la arteria pulmonar y sus ramas. No se observan defectos de llene en el árbol arterial pulmonar compatibles con trombos. Tronco de la arteria pulmonar de 23 mm de diámetro. Ateromatosis mixta, de predominio hipodenso en aorta descendente. Cardiomegalia, con relación VD/VI < 1. Grandes vasos mediastínicos sin alteraciones. No se observan linfonodos mediastínicos aumentados de tamaño. No se observa derrame pleural ni pericárdico. Árbol traqueo-bronquial principal permeable. Pulmones hipoinsuflados. Tenues micronódulos en lóbulo superior izquierdo. Imágenes reticulares subpleurales bilaterales, condensesión atelectásica en lóbulo medio y a bandas atelectásicas subsegmentarias basales izquierdas. Nódulo sólido de 7 mm de diámetro y de segmentos superior del lóbulo inferior derecho (imagen 168). Engrosamiento septos interlobares pulmonares derechos. Adenopatía hiliar izquierda de 14 mm en su eje corto. Esqueleto torácico sin lesiones.

Impresión diagnóstica:
Examen negativo para TEP. consolidación del lóbulo medio, engrosamiento de septos interlobares derechos. Nódulo sólido de aspecto inespecífico. Cardiomegalia.